Descripción de hallazgos: Árbol traqueo-bronquial principal permeable. Tapones mucosos del bronquio segmentario basal anterior del lóbulo inferior derecho. Opacidades en vidrio esmerilado y pequeños nódulos centrolobulillares mal definidos en los segmentos basales anterior y medial del LID, y en menor medida del segmento medial del LM, asociados a engrosamiento de la pared bronquial. Pulmones sin imágenes de condensación ni nódulos sospechosos. Superficies pleurales y pericardio sin alteraciones. Corazón de tamaño normal. Grandes vasos mediastínicos de trayecto y calibre normales. No se observa linfonodos mediastínicos aumentados de tamaño. Esqueleto torácico sin lesiones traumáticas ni infiltrativas evidentes.
Impresión diagnóstica: Signos de bronquiolitis infecciosa a derecha.